TC de tórax
Descripción de hallazgos: Examen técnicamente adecuado, con buena opacificación de la arteria pulmonar y sus ramas. No se observa defectos de llene en el árbol arterial pulmonar compatibles con trombos. Tronco de la arteria pulmonar de 31 mm de diámetro. Cámaras cardiacas de tamaño conservado, con relación VD/VI < 1. Aorta torácica de calibre normal. Placas calcificadas parietales aórticas y en troncos supraaórticos. Adenopatías mediastínicas subaórtica, paratraqueales inferiores y subcarinales de hasta 18 mm. Adenopatías hiliares bilaterales de hasta 11 mm. Superficies pleurales y pericardio sin alteraciones. Árbol traqueo-bronquial principal permeable. Compromiso difuso de los campos pulmonares, con áreas parcheadas en vidrio esmerilado, mayor en tercio medio y hacia las bases, asociado a retículo periférico y bronquiolectasias por tracción. No se observa panal. Áreas de mosaico pulmonar bilateral, con lobulillos de menor densidad, los que pueden corresponde a atrapamiento aéreo. Nódulo pulmonar sólido de 10 mm en el segmento anterior de lóbulo superior izquierdo (imagen 79). Leve enfisema paraseptal en los lóbulos superiores. Acuñamiento del cuerpo vertebral de T12. Hernia hiatal por deslizamiento, con ascenso del fondo y parte del cuerpo gástrico supradiafragmático. Hernia de Bochdalek derecha con contenido adiposo. Nódulo tiroideo izquierdo, hipodenso de 8 mm de diámetro. Lesiones hipodensas hepáticas evidentes en cortes superiores de abdomen, de aspecto quístico.
Impresión: Enfermedad pulmonar difusa con fibrosis, que, por sus características puede corresponder a neumonitis por hipersensibilidad en etapa crónica. Adenopatías hiliares y mediastínicas. Aumento de calibre del tronco de la arteria pulmonar, que puede traducir hipertensión pulmonar. Hernia hiatal. Ateromatosis aórtica. Nódulo tiroideo izquierdo.